TOMOGRAFÍA COMPUTADA DE TÓRAX
HALLAZGOS: Examen limitado por artefacto de movimiento, con buena opacificación de la arteria pulmonar y sus ramas. No se observan defectos de llene en el árbol arterial pulmonar compatibles con trombos. Tronco de la arteria pulmonar de 35 mm de diámetro. No se identifica dilatación de arterias bronquiales. Corazón aumentado de tamaño, principalmente a expensas de cavidades cardíacas derechas y aurícula izquierda. Se identifica comunicación interauricular con paso de contraste de derecha a izquierda (ya visto en examen previo). Relación VD/VI > 1,5 en este estudio no dirigido. Venas pulmonares dilatadas. Aorta y vasos supraaórticos de calibre normal con leve ateromatosis. No se observan linfonodos mediastínicos aumentados de tamaño. Derrame pleural bilateral de leve a moderada cuantía a izquierda y de leve cuantía a derecha. Vía aérea principal permeable. Pulmones poco insuflados. No se identifican focos de condensación. Vidrio esmerilado difuso de predominio central y en las bases asociado a leve engrosamiento septal liso y retículo periférico. Banda atelectásicas en ambas bases y língula. Calcificaciones pleurales lineales adyacentes a segmentos posteriores y al domo hepático. Cambio degenerativos dorsolumbares con acentuada cifosis, sin lesiones óseas agresivas en intratorácico. Desfibrilador implantable en región pectoral derecho con electrodos con extremos distales en aurícula derecha, seno coronario y ventrículo derecho. Catéter venoso central yugular derecho con extremo distal en unión cavo atrial.
IMPRESIÓN DIAGNÓSTICA: Examen sin evidencias de tromboembolismo pulmonar. Signos de hipertensión pulmonar con sobrecarga en las cavidades cardíacas derechas. Aparente CIA con flujo de derecha a izquierda. Severo derrame pericárdico. Derrame pleural bilateral, mayor a izquierda. Vidrio esmerilado de predominio basal y central asociado a engrosamiento septal liso, que puede estar dado en parte por congestión pulmonar e hipoinsuflación, sin poder descartar un proceso infeccioso sobreagregado u otro origen de ocupación alveolar. Enfermedad intersticial pulmonar por asbesto y placas pleurales conocidas. Leve ateromatosis aórtica y vasos supraaórticos.